TC de tórax

Antecedentes clínicos:
Sarcoma pleomórfico metastásico, estudio de re etapificación. Se cuenta con Angiotc de diciembre de 2018.

Descripción de hallazgos:
La gran masa conocida del hemitórax izquierdo ha aumentado de tamaño, ocupando prácticamente todo la caja torácica izquierda, se extiende al mediastino cruzando la línea media, así como a la pared torácica a través de los espacios costales, alcanzando el músculo pectoral menor izquierdo y el plano muscular lateral, tiene extensas áreas hipodensas de aspecto necrótico, comprime las venas subclavia y braquiocefálica izquierdas y el tronco de la arteria pulmonar, así como el corazón, rechazado hacia la derecha. Los nódulos pulmonares derechos también conocidos, de similares características a la lesión principal, han aumentado de tamaño, p.ej., un nódulo del segmento apical del lóbulo superior derecho, ha aumentado de 26 a 32 mm y un nódulo del lóbulo medio de 26 a,42 mm. Ha aparecido leve derrame pleural derecho y persiste leve derrame pleural izquierdo. Grandes vasos mediastínicos permeables. Corazón de tamaño normal, no se observa derrame pericárdico. Adenopatía paracardíaca izquierda en 8 mm. Vía aérea principal permeable, con compresión de bronquios lobares izquierdos por la masa. Lesión osteolítica del segundo arco costal anterior izquierdo, de mayor tamaño.

Impresión:
Aumento de tamaño de la masa del hemitórax izquierdo, con extensión a pared torácica y mediastino. Aumento de tamaño de los nódulos pulmonares derechos y de la lesión osteolítica costal izquierda. Aparición de leve derrame pleural derecho. Adenopatía paracardíaca izquierda.